Informe de TC de tórax
Hallazgos: Árbol tráqueo-bronquial principal permeable. Escasas imágenes de enfisema centrolobulillar. Grandes vasos mediastínicos de trayecto y calibre normal. Placas de ateroma en las paredes aórticas- No se observa nodulos pulmonares sospechosos. No se observa derrame pleural. No se observa linfonodos mediastínicos aumentados de tamaño. Corazón de tamaño normal.
Impresión: Sin evidencias de diseminación macroscópica de su enfermedad de base.